Informe de TC de tórax
Hallazgos: Árbol traqueo bronquial principal permeable. Persiste la opacidad nodular alargada de 11 mm en el segmento anterior del lóbulo superior izquierdo (imagen 87), sin cambios. Opacidades reticulares intralobulillares de predominio peribroncovascular y periféricas, con gradiente apico-basal, asociado a la presencia de bronquiectasias y bronquielectasias por tracción, pequeños focos de consolidación periférica, y escasas opacidades en vidrio esmerilado, de similar magnitud que en el estudio previo. No se observa panalización. Algunas imágenes puntiformes calcificadas bibasales, sin variaciones. Corazón de tamaño en el límite normal superior. Moderado derrame pericárdico, de similar densidad y magnitud que en estudio previo. Calcificaciones en el anillo valvular mitral, sin cambios. Grandes vasos mediastínicos de trayecto y calibre normales. Placas parietales calcificadas en aorta, arterias coronarias y tronco supraaórticos, sin variaciones. Persisten linfonodos mediastinicos de similar tamaño y características. No se observa derrame pleural. Esqueleto torácico sin lesiones traumáticas ni infiltrativas evidentes.
Impresión: Enfermedad pulmonar difusa fibrótica, morfológicamente estable con respecto a examen previo. Ateromatosis cálcica aorto-coronaria con estenosis significativa del origen de la arteria subclavia izquierda, sin variaciones. Derrame pericárdico de moderada cuantía, sin variación.